HALLAZGOS: Tráquea y bronquios principales permeables. Ocupación por material de baja densidad de bronquios segmentarios de lóbulos inferiores que no estaba presente en estudio previo. El parénquima pulmonar muestra múltiples opacidades de relleno alveolar nodulares de distribución parcheada en ambos campos, confluentes en lóbulos inferiores, que han progresado significativamente al comparar con estudio previo. Ha disminuido el componente en vidrio esmerilado especialmente en lóbulos superiores. La aorta torácica y arteria pulmonar muestran calibre normal, son permeables, no se demostró tromboembolismo pulmonar. Adenopatía mediastínica subcarinal, sin cambios. Tubo traqueal bien posicionado. Derrame pleural leve bilateral, que ha disminuido levemente respecto a control previo. Leve derrame pericárdico. Vía venosa subclavia derecha con extremo en la unión cavo atrial. Sonda enteral por esófago torácico con extremo en el abdomen. Las imágenes de abdomen superior muestran ascitis leve, y múltiples imágenes de baja densidad en el hígado, que han aumentado con respecto al control previo.
IMPRESIÓN DIAGNÓSTICA: Examen negativo para tromboembolismo pulmonar. Franca progresión del compromiso pulmonar, actualmente caracterizado por extenso relleno alveolar nodular parcheado confluente en lóbulos inferiores, si bien ha disminuido el componente en vidrio esmerilado. Múltiples lesiones hepáticas con progresión respecto a estudio previo, que en el contexto plantea como primera posibilidad abscesos.